INFORME DE TC DE TÓRAX
HALLAZGOS: Fenómenos hipoventilatorios en el aspecto posterior de ambos lóbulos inferiores. No se observa imágenes de condensación ni masas. Pequeño nódulo de 2 mm subpleural en el segmento posterior del lóbulo superior derecho. No hay derrame pleural ni neumotórax. Arbol traqueobronquial principal permeable. Corazón de tamaño normal, sin derrame pericárdico. Aorta torácica ascendente mide 31 mm. La aorta descendente mide 28 mm. El tronco de la arteria pulmonar mide 29 mm. Todos los grandes vasos del mediastino y tronco supraaórticos se encuentran permeables. Calcificaciones parietales en el arco aórtico. Múltiples adenopatías axilares de hasta 18 mm, mediastínicas paratraqueales superiores, inferiores, subcarinales, pericardiofrénicas, en la cadena mamaria interna izquierda de hasta 16 mm.